TC de tórax
Hallazgos: Tráquea y bronquios principales permeables. Múltiples imágenes quísticas de paredes finas, de tamaño y morfología variable que se distribuyen principalmente en tercios superioress de ambos campos pulmonares asociado a nódulos cavitados y no cavitados con la misma distribución . Tenue patrón de atenuación en mosaico y trazas de enfisema centrolobulillar. Pequeño broncocele en el segmento lingular inferior. Grandes vasos mediastínicos de calibre normal. Tronco de arteria pulmonar mide 28 mm. Ateromatosis cálcica de troncos supraaórticos y aorta Adenopatías mediastinicas paratraqueales y subcarinales. Superficies pleurales sin alteraciones. No se observa derrame pleural. Corazón de tamaño normal. Pericardio fino.
Impresión: Enfermedad pulmonar quística. Por su distribución y asociación a nodulos cavitados es compatible con Histiocitosis de Langherhans.